TC DE TÓRAX
HALLAZGOS: Arbol tráqueo bronquial principal permeable. Imagen quística de 8 mm en lóbulo inferior derecho. Pequeño foco subpleural de relleno alveolar en el segmento basal medial del lóbulo inferior derecho. No se observa derrame pleural ni neumotórax. Arteria pulmonar de calibre normal. Aorta de calibre conservado, con extensas placas ateromatosas calcificadas parietales, así como en troncos supraaórticos y arterias coronarias. Falta de representación de las venas yugular interna, subclavia y tronco venoso braquiocefálico a izquierda, asociada a desarrollo de extensa circulación colateral superficial. Corazón de tamaño normal. Leve derrame pericárdico. Linfonodos mediastínicos de tamaño normal. Catéter de quimioterapia en región pectoral izquierda con su extremo distal en región braquiocefálica izquierda.
IMPRESIÓN DIAGNÓSTICA: Signos de trombosis venosa crónica yugular interna, subclavia y braquiocefálica izquierda. Extensa ateromatosis aórtica, de troncos supraaórticos y de arterias coronarias. Leve derrame pericárdico.